TC DE TÓRAX
HALLAZGOS: Árbol traqueo bronquial principalpermeable. Algunos tapones mucosos bronquiolares en los lóbulos superiores, lóbulo medio, língula y lóbulos inferiores. No se observan focos de condensación. Leve engrosamiento pleuropulmonar a apical bilateral algo mayor a derecha, inespecífico. No se observa nódulos de carácter sospechoso. No se observa signos de enfermedad intersticial. Leve dilatación bronquiolar en el segmento lateral del lóbulo medio, algunas atelectasias segmentarias hacia distal, donde previamente había algunos tapones mucosos. No se identifica derrame pleural ni neumotórax. Pericardio sin alteraciones. Corazón de tamaño normal. Grandes vasos mediastínicos de calibre y trayecto normales. Placas de ateroma calcificadas en aorta y vasos supraaórticos. No se observa linfonodos mediastínicos aumentados de tamaño. Esqueleto torácico sin lesiones traumáticas ni infiltrativas evidentes. Calcificaciones mamarias izquierdas.
IMPRESIÓN: Examen sin evidencias de enfermedad pulmonar intersticial. Cambios inflamatorios de la vía aérea pequeña en el lóbulo medio. Ateromatosis aórtica.